Informe de TC de tórax
Hallazgos: Árbol traqueo-bronquial principal permeable. No se observa focos de condensación. Se ha hecho evidente un nódulo en el segmento superior del lóbulo inferior derecho de 5 mm (imagen 133). Resto de los nódulos menores de 4 mm sin cambios respecto a estudios previos. Superficies pleurales y sin alteraciones. Corazón de tamaño normal, pericardio sin alteraciones. Grandes vasos mediastínicos de calibre conservado. Algunas placas calcificadas en aorta torácica descendente. No se observa adenopatías mediastínicas, hiliares ni axilares. No se identifica lesiones óseas de aspecto agresivo. Espondilosis dorsal multisegmentaria.
Impresión: Aparición de un pequeño nódulo pulmonar en el lóbulo inferior derecho. Resto de nódulos pulmonares sin cambios. Ateromatosis aórtica.